Tomografía computada de tórax

Descripción de hallazgos:
Examen técnicamente adecuado, con buena opacificación de la arteria pulmonar y sus ramas. No se observan defectos de llene en el árbol arterial pulmonar compatibles con trombos. Tronco de la arteria pulmonar de calibre normal. Mide 27 mm de diámetro. Cámaras cardiacas de tamaño conservado, con relación VD/VI < 1. Grandes vasos mediastínicos sin alteraciones No se observa linfonodos mediastínicos aumentados de tamaño. Superficies pleurales y pericardio sin alteraciones. Árbol tráqueo-bronquial principal permeable. Bandas atelectásicas bibasales subsegmentarias. No se identifican imágenes de condensación ni nódulos mayores de 4 mm. Esqueleto torácico con múltiples lesiones osteolíticas de aspecto neoplásico de vértebras dorsales - lumbares, en esternón y en arcos posteriores de costillas. Fractura en hueso patológico de D9.

Impresión:
Examen sin evidencias de tromboembolismo pulmonar. Múltiples lesiones osteolíticas de aspecto neoplásico en cuerpos vertebrales, arcos costales y esternón, según lo descrito, compatible con diagnóstico de referencia. Fractura en hueso patológico de cuerpo vertebral de D9.